Informe de TC de tórax

Hallazgos:
Árbol traqueo-bronquial principal permeable. Bronquiectasias bilaterales cilíndricas leves, algo más destacadas en el lóbulo medio e inferiores. Retículo intralobulillar de distribución periférica , subpleural, más acentuado en las bases, de predominancia derecha. No se observa panalización. Múltiples pequeños nódulos de distribución peribronquial y subpleural, el mayor de ellos de 5 mm ubicado en el segmento anterior del LSI. Banda densa de aspecto cicatricial basal derecha. Superficies pleurales y pericardio sin alteraciones. Corazón de tamaño normal. Grandes vasos mediastínicos de trayecto y calibre normales. Ateromatosis aórtica y coronaria. No se observan linfonodos mediastínicos aumentados de tamaño. Esqueleto torácico sin lesiones traumáticas ni infiltrativas evidentes.

Impresión:
Enfermedad pulmonar intersticial inicial con patrón de posible UIP. Bronquiectasias leves bilaterales Pequeños nódulos peribronquiales y subpleurales, de naturaleza indeterminada. Ateromatosis aórtica y coronaria.